Informe de TC de tórax
Hallazgos: Examen técnicamente adecuado, con buena opacificación de la arteria pulmonar y sus ramas. No se observan defectos de llene en el árbol arterial pulmonar compatibles con trombos. Tronco de la arteria pulmonar de 33 mm de diámetro. Cámaras cardiacas de tamaño conservado, con relación VD/VI < 1. Grandes vasos mediastínicos sin alteraciones. No se observan linfonodos mediastínicos aumentados de tamaño. Superficies pleurales y pericardio sin alteraciones. Árbol traqueo-bronquial principal permeable. Condensación con broncograma aéreo que compromete el aspecto más periférico de los segmentos anterior y posterior del LSD. Otros pequeños focos de relleno alveolar en segmento lateral del LM, segmento superior y anteromedial del LII. No se observan imágenes nodulares sospechosas.. Esqueleto torácico sin lesiones traumáticas ni infiltrativas evidentes. Quistes renales bilaterales.
Impresión: Examen sin evidencias de tromboembolismo pulmonar. Focos de condensación de predominio en segmento posterior y anterior del LSD, de aspecto inflamatorio - infeccioso. Dilatación del tronco de la arteria pulmonar. Quistes renales bilaterales.